TC de tórax
Hallazgos: Tráquea y bronquios principales permeables. La masa parenquimatosa del segmento superior del lóbulo inferior izquierdo se ha extendido, aumentando su contacto con la superficie mediastínica y extendiéndose hacia los segmentos basales del lóbulo inferior, siguiendo los ejes broncovasculares. A nivel del lóbulo inferior izquierdo se observa engrosamiento del intersticio peribroncovascular y septal, que puede corresponder a compromiso del conectivo linfático. Los nódulos pulmonares descritos en TC previa no han aumentado de tamaño. Bandas atelectásicas en lóbulo medio y lóbulo inferior derecho. No observo derrame pleural. Aumento de tamaño de adenopatías prevasculares izquierdas, la de mayor tamaño miden 14 mm (medía 7 mm) y 13 mm (medía 8 mm). Las adenopatías mamaria interna e hiliar izquierdas no presentan variaciones de tamaño. Aumento del compromiso lítico óseo descrito previamente.
Impresión: Aumento de tamaño de la masa del lóbulo inferior izquierdo y de las adenopatías mediastínicas. Múltiples nódulos pulmonares pequeños, estables en tamaño. Aumento de las lesiones líticas óseas.